TC DE TÓRAX

HALLAZGOS:
Tráquea y bronquios principales permeables. Atelectasia de gran parte del pulmón izquierdo. Masa pulmonar en lóbulo superior izquierdo con densidad de partes blandas, parcialmente definible en este examen sin contraste, de aproximadamente 105 x 66 x 99 mm en sus principales ejes, que se extiende al mediastino en su tercio superior anterior y medio hasta el hilio pulmonar izquierdo y estenosa el bronquio para LSI y para el LID, contactando el arco aórtico en su aspecto lateral. Severo derrame pleural izquierdo, con algunos signos de loculación. No se observa derrame pleural a derecha. Múltiples adenopatías cervicales inferiores de hasta 11 mm, paratraqueales superiores derechas e izquierdas de hasta 12 mm, paratraqueal inferior derecha de hasta 18 mm, hiliares de hasta 14 mm, mamaria interna izquierda de 9 mm, prevasculares de hasta 14 mm y supradiafragmática izquierda de 13 mm. No se observa foco de condensación. No se observa nódulos pulmonares sospechosos en el parénquima pulmonar a derecha. Corazón de tamaño normal. Leve derrame pericárdico. Placas calcificadas coronarias. Marcapasos en la pared torácica izquierda con electrodos continuos en auricula y ventrículo derechos. Aorta de calibre conservado con calcificaciones parietales. Tronco de la arteria pulmonar mide 27 mm. Cambios degenerativos de la columna vertebral en su segmento torácico, sin lesiones infiltrativas evidentes

IMPRESIÓN DIAGNÓSTICA:
Masa de aspecto neoplásico en el lóbulo superior izquierdo con extensión al mediastino y al hilio pulmonar asociada a múltiples adenopatías mediastínicas e hiliares. Severo derrame pleural izquierdo con atelectasia de gran parte del pulmón izquierdo. Ateromatosis aortica-coronaria